Tomografía computada de tórax
Hallazgos: Árbol traqueobronquial principal permeable. No se observa focos de condensación. Atelectasias subsegmentarias en segmento lateral del lobulo medio. No se observa derrame pleural. No se observan linfonodos mediastínicos aumentados de tamaño. Corazon de tamaño normal. Calcificaciones en arterias coronarias. Grandes vasos mediastínicos de trayecto y calibre normales, permeables. Superficies pleurales y pericárdicas sin alteraciones. En la fosa supraclavicular derecha entre los músculos trapecio y esplenio se observa una imagen ovalada con densidad adiposa, que mide 93 x 46 mm, sin calcificaciones, con una aparente fina cápsula periférica, sin significativo efecto de masa sobre las estructuras vecinas. Imágenes compatibles con cálculos en el lumen vesicular.
Impresión: Lesión de estirpe lipomatosa en fosa supraclavicular derecha. Ateromatosis coronaria.